Descripción de hallazgos: Vía aérea principal permeable. Alteración pulmonar difusa caracterizada por retículo subpleural bilateral de extensión limitada, asociado a vidrio esmerilado difuso extenso, en focos nodulares hacia lóbulos inferiores, sin un evidente gradiente ápico basal, bronquiectasias ni panalización. Engrosamiento difuso de la vía aérea periférica. No se observan focos de condensación ni nódulos mayores de 5 mm. Sin derrame pleural. Aorta y vasos supraaórticos de trayecto y calibre habitual. Ateromatosis cálcica aórtica. El tronco de la arteria pulmonar mide 34 mm. Adenopatía paratraqueal inferior derecha de 11 mm. Corazón de tamaño normales sin derrame pericárdico. Sin lesiones óseas de aspecto agresivo. Colecistolitiasis. Divertículos de colon no complicados. Aneurisma parcialmente calcificado de la arteria esplénica de 12 mm.
Impresión diagnóstica: Alteración pulmonar difusa con vidrio esmerilado como hallazgo predominante, el diagnóstico diferencial es extenso, e incluye enfermedad pulmonar intersticial y compromiso inflamatorio - Infeccioso (en especial neumonía por germen oportunista). Signos de hipertensión pulmonar. Colecistolitiasis. Divertículos de colon no complicados.